TC de tórax
Hallazgos: Vía aérea principal permeable. No se observan imágenes de condensación. No se observa derrame pleural ni neumotórax. Grandes vasos mediastínicos de trayecto y calibre normales. Corazón de tamaño normal. Engrosamiento parietal del esófago medio de 37 mm de longitud, especialmente hacia su aspecto anterior, asociado a leve dilatación a proximal y compresión de la aurícula izquierda. Adenopatía cervical inferior derecha 24 mm. Adenopatías periesofágica, subcarinal y adyacente a la aorta descendente. Linfonodos mediastínicos paratraqueales inferiores izquierdos de hasta 10 mm.
Impresión: Engrosamiento parietal de esófago medio de aspecto neoplásico. Adenopatías cervicales inferiores y mediastínicas.